TC de tórax
Hallazgos: Acentuado enfisema pulmonar bilateral. Densidades lineales de aspecto cicatricial en el segmento ápico posterior y segmento anterior del lóbulo superior izquierdo. El árbol tráqueo bronquial principal se observa permeable. No se observa linfonodos mediastínicos aumentados de tamaño. Abundante placas calcificadas en las paredes aórticas y sus ramas supraórticas. By pass coronario. Suturas metálicas esternales.